TC de tórax

Hallazgos:
Vía aérea principal permeable. Cambios post resección parcial del LID, con menor volumen, elementos de sutura metálicos e imagen lineal de densidad de partes blandas de la pared torácica lateral derecha. También hay cambios postratamiento paravertebrales izquierdos. Atelectasias subsegmentarias basales izquierdas. No se observa imágenes de condensación ni han aparecido nódulos pulmonares. Nódulos pleurales derechos de baja densidad y de distintos tamaños, de hasta 28 mm en el lóbulo medio, se distribuyen en los tercios medio e inferior, particularmente en la superficie pleural diafragmática; no sobrepasan el plano muscular intercostal ni determinan evidente compromiso costal. Otra lesión nodular de baja densidad ovalada de 34 mm en el tejido adiposo paracardíaco derecho. Leve a moderado derrame pleural derecho. Corazón de tamaño normal. No se observa derrame pericárdico. Grandes vasos mediastínicos de calibre normal. El tronco de la arteria pulmonar mide 25 mm. No se observaron adenopatías mediastínicas. No se observa lesiones óseas de aspecto destructivo.

Impresión:
Nódulos pleurales derechos y masa paracardíaca derecha, según lo descrito. Considerar diseminación neoplásica de primario conocido. Leve a moderado derrame pleural derecho.